Informe de TC de tórax
Hallazgos: Árbol tráqueo-bronquial principal permeable. Pequeño nódulo periférico ubicado en el segmento posterior del lóbulo superior derecho, mide 2 mm (imagen 44). Imágenes intersticiales con un patrón reticular fino de distribución periférica, bilaterales, ubicadas en relación a los segmentos basales, de mayor cuantía a derecha, donde a nivel del segmento basal posterior tienden a confluir formando un foco de relleno alveolar. No se observa imágenes de panalización. También el pequeño foco de relleno alveolar en el lóbulo inferior izquierdo, periférico. Leve engrosamiento pleural derecho en relación foco de condensación descrito. No se observa derrame pleural. Patrón reticular periférico en el lóbulo medio, asociado a dilatación bronquial que estaba presente en estudio anterior y no presenta variaciones. Grandes vasos mediastínicos de calibre y trayecto normales. Corazón de tamaño normal. Pericardio sin alteraciones. No se observa linfonodos mediastínicos aumentados de tamaño. En el cuerpo vertebral de T6 y séptimo arco costal izquierdo se identifican lesiones líticas ovaladas de contornos bien definidos, sin compromiso cortical evidente.
Impresión diagnóstica: Nódulo pulmonar derecho, de naturaleza indeterminada. Opacidades lineales en basales y pequeños focos de relleno alveolar que puede estar en contexto inflamatorio. Plantean el resto de la densidad con toxicidad de quimioterapia. Se sugiere controlar. Lesiones líticas inespecíficas en el cuerpo de T6 y 7º arco costal izquierdo.